Hallazgos: Árbol traqueo-bronquial principal permeable. Disminución de volumen del pulmón izquierdo Parénquima pulmonar sin imágenes de condensación ni nódulos de aspecto sospechoso. Engrosamiento difuso de la superficie pleural izquierda, más hacia su aspecto posterior, asociado a la presencia de imágenes de mayor densidad. Esto se acompaña de algunas opacidades en banda periféricas de aspecto cicatricial de los segmentos basales y posteriores del LII y nódulos de hasta 11 mm. Corazón de tamaño normal. No se observa derrame pericárdico. Grandes vasos mediastínicos de trayecto y calibre normales No se observan linfonodos mediastínicos aumentados de tamaño. Nódulo de partes blandas paravertebral izquierda a la altura del 2° arco costal, bien delimitada, de 27 x 15 mm. Esqueleto torácico sin lesiones óseas destructivas.
Impresión diagnóstica: Engrosamiento pleural izquierdo y opacidades de aspecto cicatricial basales izquierdas y disminución de volumen del pulmón izquierdo, en posible contexto de post-pleurodesis. Correlacionar con antecedentes clínicos Nódulo paravertebral superior izquierdo de aspecto indeterminado.